TC de tórax
Descripción de hallazgos: Examen limitado por artefacto de movimiento respiratorio. Tráquea y bronquios principales permeables, con engrosamiento de las paredes bronquiales. Derrame pleural severo bilateral, con atelectasias pasivas parcial del LSD y LM y casi completa del LID y LII, permaneciendo ventilado sólo el segmento basal medial a derecha y los segmentos superior y anteromedial a izquierda. Los segmentos pulmonares que permanecen ventilados, presentan escasas opacidades centrolobulillares, y densidad heterogénea, lo que se puede atribuir a la adquisición en espiración. Sin imágenes de condensación. Corazón aumentado de tamaño, con extensas calcificaciones y signos de degeneración caseosa del anillo mitral. No se observa derrame pericárdico. Grandes vasos mediastínicos de trayecto y calibre normales. El tronco de la arteria pulmonar mide 28 mm. Extensa ateromatosis calcificada aorto-coronaria, con compromiso de troncos supraaórticos. No se observan linfonodos mediastínicos aumentados de tamaño. Esqueleto torácico sin lesiones traumáticas ni infiltrativas evidentes. Sonda enteral con extremo en esófago distal. Incidentalmente se identifica líquido libre a nivel abdominal.
Impresión: Derrame pleural bilateral severo, con atelectasias pasivas de lóbulos inferiores. Signos de bronquiolitis infecciosa en los segmentos ventilados. Cardiomegalia. Degeneración caseosa del anillo mitral. Ateromatosis calcificada aorto-coronaria.